Informe de TC de tórax
Hallazgos: Árbol tráqueo-bronquial principal permeable. Pulmones regularmente insuflados, sin imágenes de condensación. Reducción de volumen pulmonar y bronquiectasias cilíndricas y varicosas comprometiendo lóbulos medio y superior derecho, hay pequeñas calcificaciones en relación a ellas, de aspecto secuelar. Engrosamiento de septos interlobulillares de ambas bases, más notorio a derecha. Atelectasias subsegmentarias bibasales. No se observa derrame pleural. No se observa linfonodos mediastínicos aumentados de tamaño. Corazón aumentado de tamaño, a expensas de las aurículas, especialmente de la derecha. Grandes vasos mediastínicos de trayecto y diámetro normales, con placas de ateroma calcificadas en aorta y troncos supraaórticos. Imágenes hipodensas, nodulares en el parénquima hepático, la mayor de 12mm, inespecíficas.
Impresión: Bronquiectasias de lóbulos medio y superior derecho, en contexto de cambios secuelares. Cardiomegalia. Engrosamiento septal bibasal asimétrico, considerar que sea secundario a edema intersticial. Enfermedad ateromatosa de aorta y troncos supraaórticos..